TC de tórax

Hallazgos:
Persiste una comunicación amplia entre el área de la anastomosis esófago gástrica y la cavidad pleural derecha. A este nivel persiste una colección de discreto menor tamaño que en el estudio previo, alcanzando un espesor que no supera los 15 mm, en su interior se ubica un drenaje tipo pig tail, bien posicionado y hay leve cantidad de gas en esta cavidad. Tráquea y bronquios principales permeables, cánula de traqueostomía bien posicionada. En el parénquima pulmonar persiste compromiso de aspecto intersticial difuso, con elementos de fibrosis, a nivel del lóbulo inferior izquierdo ha aumentado el componente de condensación parenquimatosa, respecto a control previo. No se observa derrame pleural a izquierda. No se observa neumotórax. Estructuras vasculares y mediastínicas de calibre normal, permeables. Ha disminuido significativamente de tamaño la colección de la pared torácica izquierda, la cual presenta un drenaje tipo pig tail en su interior, bien posicionado, la colección tiene un espesor de alrededor de 15 mm.

Impresión:
Colección del plano pleural derecho fistulizada al área de la anastomosis esófago-gástrica, de discreto menor tamaño que en estudio previo. Colección de la pared torácica izquierda, con drenaje percutáneo y de menor tamaño que en estudio previo. Enfermedad pulmonar difusa con elementos de fibrosis. Hallazgos compatibles con una neumonia del lóbulo inferior izquierdo.